Hallazgos: Tráquea y bronquios principales permeables. No se identifican condensaciones ni nódulos. Superficies pleurales lisas. Corazón de tamaño normal. Pericardio sin alteraciones. No se identifican linfonodos mediastínicos aumentados de tamaño. Esqueleto óseo sin alteraciones. En la región axilar y pectoral derecha, se observa un engrosamiento y aumento de la densidad de los planos cutáneos superficiales, irregularidad y pérdida de continuidad de la piel, asociado a moderada cantidad de enfisema y linfonodo axilar aumentado de tamaño. Edema en las partes blandas del brazo derecho. No se observan colecciones profundas ni lesiones expansivas. Planos musculares de aspecto tomográfico normal.
Impresión diagnóstica: Cambios inflamatorios de las partes blandas superficiales de la región axila y pectoral derecha, asociada a adenopatías de aspecto reactivo.